Informe de TC de tórax
Descripción de hallazgos: Suturas continuas de esternotomía. Se logra adecuado contraste a nivel de arteria pulmonar y ramas segmentarias.No se observan defectos de llene sugerentes de trombos.Arteria pulmonar a nivel de la bifurcación es de 31mm. Cámaras cardiacas de tamaño normal, sin desviación de septo y con relación VD/VI menor a 1. Árbol tráqueo-bronquial principal permeable. Grandes vasos mediastínicos de trayecto y calibre normal. Pulmones bien insuflados, Atelectasia basal izquierda y opacidad en vidrio esmerilado en lóbulo inferior izquierdo, segmentos superior y basal posterior, inespecificos. No se observa derrame pleural. No se observa linfonodos mediastínicos aumentados de tamaño.
Impresión diagnóstica: Examen negativo para tromboembolismo pulmonar.